Hallazgos: Vía aérea principal permeable. Opacidades pleuropulmonares periféricas, asociadas a distorsión de la arquitectura pulmonar y signos de fibrosis de predominio en lóbulos superiores, con bronquiolectasias por tracción y disminución de volumen en segmento apicales. Suturas metálicas en lóbulo superior derecho. Pericardio sin alteraciones. Corazón de tamaño normal. Grandes vasos mediastínicos de trayecto y calibre normales. Linfonodos subcarinales de hasta 15 mm. Esqueleto torácico sin lesiones destructivas.
Impresión diagnóstica: Control de fibroelastosis pleuropulmonar, sin cambios significativo respecto a estudio previo. Discreto aumento de tamaño de linfonodos mediastínicos, podría ser reactivos.